Hallazgos: Tráquea y bronquios de calibre normal, permeables. No se han agregado lesiones nodulares pulmonares de aspecto sospechoso. No se identifican imágenes de condensación Superficies pleurales y pericardio sin alteraciones. Corazón de tamaño normal. Grandes vasos mediastínicos de calibre y trayecto normal. No se observan linfonodos mediastínicos ni axilares aumentados de tamaño. No se han identifican lesiones óseas destructivas en el esqueleto torácico.
Impresión: Examen sin evidencias de diseminación al tórax de primario conocido.